Informe de TC de tórax

Hallazgos:
En la aorta torácica, a nivel de T5-T6, distal al nacimiento de los vasos supraaórticos, se identifica un flap de disección que se extiende hasta la aorta torácica a nivel de T10, con el lumen falso parcialmente trombosado en su aspecto más proximal. Inmediatamente distal se identificaban otros dos flap de disección, con todos los lúmenes permeables y un punto de entrada a nivel de T10. El flap de disección se extiende hasta ambas arterias ilíacas comunes. Vasos supraaórticos de calibre y trayecto conservados. Tronco de la arteria pulmonar de 26 mm de diámetro. Corazón de tamaño normal. Linfonodos mediastínicos de tamaño normal. Superficies pleurales y pericardio sin alteraciones. Árbol traqueo-bronquial principal permeable. No se observan imágenes de condensación ni nódulos. Leve enfisema paraseptal en lóbulos superiores. Retículo subpleural en porciones declives de ambos pulmones Cambios degenerativos de la columna dorsal.

Impresión:
Disección aórtica tipo B, que se extiende hasta ambas arterias ilíacas comunes. Enfisema pulmonar paraseptal. Retículo subpleural bilateral